TC DE TÓRAX
HALLAZGOS: Micromódulos agrupados, de distribución peri bronquial en segmento apical de lóbulo superior derecho, y escasos micro nódulos en lóbulo superior izquierdo. Bronquiectasia cilíndrica y elementos sugerentes de atrapamiento aéreo en nódulos inferiores. Como variante anatómica se ve una vena cava superior izquierda persistente que drena hacia el seno coronario, el retorno venoso pulmonar es normal. Tenues opacidades reticulares subpleurales en lóbulos inferiores, de patrón no específico. El nódulo de mayor tamaño se encuentra ubicado en el segmento medial del lóbulo medio, mide aproximadamente 8 mm. No se demuestra adenopatías mediastínicas. La aorta y la arteria pulmonar son de calibre normal. Corazón de tamaño conservado.
IMPRESIÓN: Patrón micronodular agrupado, de predominio en lóbulo superior derecho, con un nódulo de mayor tamaño en el lóbulo medio, tenues opacidades intersticiales en las bases y alteración de la vía aérea manifestada como bronquiectasia - atrapamiento aéreo, estos elementos pueden ser manifestación pulmonar de artritis reumatoide, si bien la imagen del lóbulo superior derecho también plantea infección por mico bacteria entre diagnóstico diferencial.